Informe de TC de tórax
Hallazgos: Examen técnicamente adecuado, con suficiente opacificación de la arteria pulmonar principal y sus ramas. Arteria pulmonar y sus ramas lobares y segmentarias sin defectos de llene luminales sugerentes de trombos. Tronco de la arteria pulmonar de calibre normal. Relación ventrículo derecho-ventrículo izquierdo < 1. Aorta torácica de calibre conservado, con placas de ateroma parcialmente calcificadas parietales, así como en los troncos supraaórticos. Sin focos de condensación. Nódulo de 3 mm en el segmento posterior del lóbulo superior derecho (imagen 108). No se observa nódulos sospechosos. Atelectasias subsegmentarias bibasales. Pleura y pericardio sin alteraciones. Corazón de tamaño normal. Sin linfonodos mediastínicos o hiliares mayores a 10 mm. No se observa lesiones óseas destructivas.
Impresión diagnóstica: Examen sin evidencia de tromboembolismo pulmonar. Ateromatosis aórtica y de ramas supraaórticas. Pequeño nódulo pulmonar de lóbulo superior derecho de naturaleza indeterminada.